INFORME DE TC DE TÓRAX

DESCRIPCIÓN DE HALLAZGOS:
Árbol traqueo-bronquial principal permeable. Leve engrosamiento de las paredes bronquiales. Incontables nódulos pulmonares sólidos distribuidos en forma difusa y bilateral, compatibles con implantes secundarios, el de mayor tamaño localizado en el segmento superior del lóbulo inferior derecho, que mide 38 mm de diámetro mayor. Áreas de engrosamiento de los septos interlobulillares en forma bilateral y difusa. Derrame pleural bilateral, de moderada cuantía a derecha y leve a izquierda, asociado a aatelectasias pasivas bilaterales. Corazón de tamaño normal. No se observa derrame pericárdico. Leve dilatación del tronco de la arteria pulmonar, mide 32 mm. El resto de los grandes vasos mediastínicos de trayecto y calibre normales. Aisladas placas de ateroma calcificadas en el cayado aórtico y en la aorta abdominal. Adenopatías paratraqueales superiores e inferiores derechas, subcarinales, prevasculares, sub aórticas, paraesternales y prepericárdicas, siendo las de mayor tamaño las subcarinales, que miden 11 mm en su eje menor. Esqueleto torácico sin lesiones traumáticas ni infiltrativas evidentes. Hígado disminuido de tamaño, de contornos nodulares, con una lesión focal de 40 mm en el segmento VIII. Bazo aumentado de tamaño, mide 15 cm en su eje mayor. Moderada cantidad de líquido libre intra abdominal. Nódulo subcutáneo derecho de 11 mm.

IMPRESIÓN:
Incontables nódulos pulmonares sólidos bilaterales, compatibles con implantes secundarios. Engrosamiento septal interlobulillar, que puede estar dado por linfangitis carcinomatosa. Parece menos probable que esté dado por edema pulmonar. Adenopatías mediastínicas. Leve dilatación del tronco de la arteria pulmonar. Ateromatosis aórtica. Signos de daño hepático crónico, asociado a hipertensión portal, con esplenomegalia y ascitis moderada. Lesión focal hepática del lóbulo derecho.